Informe de TC de tórax
Hallazgos: Árbol traqueo-bronquial principal permeable. Pulmones poco insuflados. Algunas áreas de retículo subpleurales en segmentos basales posteriores de los lóbulos inferiores, de aspecto inespecífico. No se observa focos de condensación ni nódulos sospechosos. No se observa derrame pleural ni pericárdico. Corazón de tamaño normal. Grandes vasos mediastínicos de trayecto y calibre normales. No se observa linfonodos mediastínicos aumentados de tamaño. Espondilosis dorsal. No se observa lesiones óseas traumáticas ni infiltrativas.
Impresión diagnóstica: Examen sin hallazgos de significado patológico específico.